Descripción de hallazgos:
Árbol traqueo bronquial permeable. Nódulos pulmonares bilaterales calcificados de aspecto benigno. Superficies pleurales y pericardio sin alteraciones. Corazón de tamaño normal. Grandes vasos mediastínicos de calibre y trayecto conservado. Placas ateromatosas calcificadas de pared aórtica. No se observan linfonodos aumentados de tamaño en el mediastino. No se observa lesiones óseas traumáticas ni destructivas en el esqueleto torácico. Espondilosis dorsal.

Impresión diagnóstica:
Nódulos pulmonares calcificados de aspecto benigno. Ateromatosis aórtica.